Tomografía computada de tórax

Descripción de hallazgos:
Nodulo tiroideo derecho. Árbol traqueo bronquial principal permeable y de calibre conservado. Tubo endotraqueal con su extremo distal a 9 cm de la carina. Sonda enteral con su extremo distal en antro gástrico. Condensación pulmonar en los segmentos basales de ambos lóbulos inferiores. Pequeño nódulo parcialmente calcificado de 3 mm en el segmento apical del lóbulo superior derecho. No se observa neumotórax. Pequeño derrame pleural bilateral. Dilatación y elongación de la aorta torácica de hasta 5 cm en su diámetro máximo, asociado a múltiples placas calcificadas parietales. Tronco de arteria pulmonar de calibre normal. Troncos arteriales supraaórticos de calibre normal. Corazón de tamaño normal, sin derrame pericárdico. Múltiples calcificaciones en ambas arterias coronarias. No se identifican adenopatías mediastínicas.

Impresión diagnóstica:
Condensación pulmonar bibasal. Dilatación de aorta torácica. Ateromatosis cálcica aórtica y coronaria. Pequeño nódulo pulmonar derecho de aspecto benigno.